Tomografía computada de tórax
Hallazgos: Tráquea permeable con leve desplazamiento a derecha. Árbol bronquial principal permeable y de calibre normal. Aumento marcado de tamaño del lóbulo tiroideo izquierdo con extensión al mediastino superior, con múltiples imágenes nodulares hipodensas y que mide 35 x 42 x 58, en sus ejes transversal, anteroposterior y cefalocaudal, respectivamente. Determina desplazamiento de la tráquea y la carótida común izquierda y comprime parcialmente la yugular izquierda. No se observan focos de condensación. Opacidad nodular en vidrio esmerilado, de 6 mm a nivel de la bifurcación de los segmentos basales del lóbulo inferior derecho (imagen 191). No se observa derrame pleural ni neumotórax. Grandes vasos mediastínicos de calibre y trayecto normal. No se observan linfonodos mediastínicos aumentados de tamaño. No se observan lesiones óseas de aspecto agresivo. En segmentos visibles del abdomen se identifica dilatación segmentaria focal de la vía biliar intrahepática, en al menos en 3 segmentos y de causa no evidente. Vía biliar extrahepática dilatada, mide hasta 15 mm.
Impresión: Bocio multinodular con extensión intratorácica. Opacidad nodular en vidrio esmerilado en el lóbulo inferior derecho, de aspecto indeterminado. Si bien pudiera ser inflamatoria, puede ser controlado entre 6 a 8 semanas. Dilatación segmentaria focal de la vía biliar intra hepática, que se sugiere evaluar con colangio-RM de estimarse necesario.